INFORME DE TC DE TÓRAX

HALLAZGOS:
Árbol tráqueo-bronquial principal permeable. No se observa imágenes de condensación. Nódulo de 6 mm, con centro hipodenso (imagen 148) ubicado en língula inferior. Pequeña atelectasia basal subsegmentaria derecha Superficies pleurales y pericardio sin alteraciones. Corazón de tamaño normal. Aorta y arteria pulmonar de trayecto y calibre normales. No se observa linfonodos mediastínicos aumentados de tamaño. Esqueleto torácico sin lesiones traumáticas ni infiltrativas evidentes.

IMPRESIÓN:
Nódulo pulmonar lingular inferior, indeterminado. Se sugiere controlar.